INFORME DE TC DE TÓRAX

HALLAZGOS:
Tubo traqueal bien posicionado. Tráquea y bronquios principales permeables, de calibre normal. Menor insuflación pulmonar. Disminución de la densidad y tamaño de los múltiples focos de condensación de las regiones superiores y medias de ambos campos pulmonares. Persiste similar el mayor compromiso determinado por condensaciones en lóbulos inferiores. No se observa derrame pleural ni neumotórax. Disminución de tamaño de las adenopatías paratraqueales e hiliares derechas, actualmente de hasta 11 mm. Dilatación biauricular, sin cambios. Sin derrame pericárdico. Aorta ascendente de hasta 42 mm. Restantes segmentos de calibre normal. Persiste la dilatación del tronco de la arteria pulmonar, mide 40 mm. Sonda enteral con extremo distal en cuerpo gástrico. Catéter venoso central yugular derecho con extremo distal en la vena cava superior. Un segundo catéter subclavio derecho, con extremo distal en vena braquicefálica izquierdo.

IMPRESIÓN DIAGNÓSTICA:
Disminución de la densidad y tamaño de algunos focos de condensación descritos en el estudio previo. Persiste el mayor compromiso de LLII. Resto del estudio sin cambios significativos.